TC de tórax
Hallazgos: Árbol traqueo-bronquial principal permeable. Tráquea y bronquios principales permeables. En el presente estudio han aparecido opacidades en vidrio esmerilado, bilaterales, de predominio periférico y con distribución peribroncovascular, mal definidas. No han nódulos de aspecto sospechoso. Leve enfisema paraseptal y trazas de enfisema centrolobulillar, estables. Superficies pleurales y pericardio sin alteraciones. Corazón de tamaño normal. Grandes vasos mediastínicos de calibre y trayecto normales. Placas ateromatosas parcialmente calcificadas en el cayado aórtico, arterias coronarias, en troncos supraaórticos y en la aorta descendente con superficie irregular. No se observa linfonodos mediastínicos aumentados de tamaño. Esqueleto torácico sin lesiones infiltrativas evidentes. Secuelas traumáticas costales izquierdas. Reservorio de quimioterapia posicionado en la región pectoral derecha, con catéter con extremo distal en vena cava superior.
Impresión diagnóstica: Estudio sin evidencias de metástasis torácica de primario conocido. Imágenes en vidrio esmerilado bilaterales de predominio peribroncovascular que puede corresponder a proceso inflamatorio. Dentro de los diagnósticos posibles considerar neumonía organizada o reacción a drogas. Leve enfisema pulmonar, estable. Ateromatosis aortocoronaria.